HALLAZGOS: Masa de aspecto neoplásico, de 7 cm de diámetro aprox, que posiblemente corresponde a un conglomerado de adenopatías, que se extiende desde la región cervical al mediastino rodeando las estructuras broncovasculares e invadiendo el tronco venoso braquiocefálico izquierdo. Esta lesión alcanza la pared del esófago, la cual se observa moderadamente engrosada en forma concéntrica en la región superior. Adenopatías hiliares y mediastínicas, bilaterales, con tendencia a formar conglomerados, el más destacado en la región basal izquierda adyacente a la aurícula izquierda y la aorta descendente de 5.1 x 3.7 cm. Aterosclerosis aórtica y coronaria. Corazón de tamaño normal. Tráquea desplazada a derecha. Enfisema pulmonar centrolobulillar y paraseptal moderado, mayor en los lóbulos superiores. Nódulos y masas pulmonares bilaterales, la mayor de ellas ubicadas en lóbulo inferior izquierdo de 4.1 cm. Algunos de los nódulos se observan con cavitación central. Placas pleurales bilaterales, parcialmente cálcicas, de distribución parcheada. No se observa derrame pleural. No se observa lesiones óseas destructivas.
IMPRESIÓN DIAGNÓSTICA: Masa de aspecto neoplásico cervical con extensión al mediastino que impresiona corresponder a un conglomerado de adenopatías. Adenopatías mediastínicas e hiliares de aspecto neoplásico. Metástasis pulmonares. Enfisema pulmonar. Placas pleurales bilaterales compatibles con enfermedad pleural relacionada al asbesto.